Informe de TC de tórax

Descripción de hallazgos:
Se compara con estudio del 1° de junio de 2012. Tráquea y bronquios centrales permeables. No observo adenopatías mediastínicas hiliares ni supraclaviculares. La aorta y la arteria pulmonar de calibre normal. Corazón de tamaño conservado. No hay derrame pleural ni pericárdico. Persiste un nódulo de 6 mm en el segmento anteromedial del lóbulo inferior izquierdo, que no ha variado significativamente respecto de estudio previo. No observo nuevos nódulos pulmonares.

Impresión:
Estudio sin variación significativa respecto de estudio previo y sin evidencias de adenopatías torácicas actuales.